Tomografía computada de tórax
Hallazgos: Árbol traqueo-bronquial principal permeable. Traqueoceles en el aspecto posterolateral derecho. No se observan imágenes de condensación ni nódulos sospechosos. Tenue retículo subpleural bilateral, de aspecto hipoventilatorio. Superficies pleurales sin alteraciones. Corazón de tamaño normal. No se identifica derrame pericárdico. Grandes vasos mediastínicos de trayecto y calibre normales. Leve ateromatosis aórtica parcialmente calcificada. Adenopatía paratraqueal inferior derecha de 14 mm. Esqueleto torácico sin lesiones de aspecto agresivo. Fracturas no desplazadas de aspecto agudo en el aspecto anterolateral del sexto y séptimo arcos costales derechos. Leve edema del tejido celular subcutáneo torácico derecho. Pequeña hernia hiatal por deslizamiento.
Impresión: Fracturas agudas no desplazadas del sexto y séptimo arcos costales derechos. Adenopatía paratraqueal derecha, inespecífica. Leve ateromatosis aórtica. Pequeña hernia hiatal.